Informe de TC de tórax
Hallazgos: Árbol traqueo-bronquial principal permeable. Pulmones adecuadamente insuflados, sin imágenes de condensación. Cambios fibrocicatriciales bi-basales y apicales bilaterales. Nódulo sólido en el segmento superior del LII adyacente a la cisura, de 5 mm. Superficies pleurales y pericardio sin alteraciones. Corazón de tamaño normal. Grandes vasos mediastínicos de trayecto y calibre normales. Linfonodo paracardiaco izquierdo de 6 mm. Nóduos tiroideos izquierdos, de hasta 11 mm. Esqueleto torácico sin lesiones traumáticas ni infiltrativas evidentes.
Impresión diagnóstica: Nódulo pulmonar izquierdo de naturaleza indeterminada. Nódulos tiroideos.